INFORME DE TC DE TÓRAX
HALLAZGOS: Tronco de la arteria pulmonar de calibre normal. Ramas principales e intrapulmonares son permeables, sin evidencia de tromboembolismo. La aorta torácica es de calibre normal, sin alteraciones parietales. Déjame pleural derecho leve, sin cambios significativos, escasas burbujas de gas en la cisura y vértice de la cavidad pleural derecha. Corazón de tamaño conservado, sin dilatación de ventrículo derecho. Cicatrices con material de sutura en lóbulo superior derecho. Pulmones adecuadamente insuflados, presentando atelectasia pasiva parcial del lóbulo inferior derecho. Engrosamiento septal y cisural liso a derecha en el contexto de derrame pleural. Nódulos pulmonares, que no han variado respecto la tomografía previa.
IMPRESIÓN DIAGNÓSTICA: Examen negativo para tromboembolismo pulmonar actual. Derrame pleural derecho. Nódulos pulmonares de naturaleza indeterminada.